Tomografía computada de tórax
Hallazgos: Árbol traqueo bronquial permeable. No se observan imágenes de condensación. Pequeños nódulos calcificados en base pulmonar derecha, benignos. No han aparecido otros nódulos. Superficies pleurales y pericardio sin alteraciones. Aorta ascendente de diámetro aumentado, de 44 mm, sin cambios respecto a estudio previo. Aorta descendente y tronco de arteria pulmonar de calibre conservado. Ateromatosis aórtica y coronaria. Corazón de tamaño conservado. Linfonodo retrotraqueal de similar tamaño desde 2015. Hernia hiatal por deslizamiento. No se observan lesiones óseas destructivas en el esqueleto torácico. Espondilosis dorsal.
Impresión diagnóstica: Dilatación de aorta ascendente, sin cambios. Ateromatosis aórtica y coronaria. Hernia hiatal.